Hallazgos:
Árbol tráqueo-bronquial principal permeable. Nódulo de 3 mm en el lóbulo superior izquierdo no muestra variaciones (imagen 44). Superficies pleurales y pericardio sin alteraciones. Corazón de tamaño normal. Grandes vasos mediastínicos de trayecto y calibre normal. Ateromatosis de las arterias coronarias derecha e izquierda, arco aórtico, y tiroidea superior. No se observan linfonodos mediastínicos aumentados de tamaño. Esqueleto torácico sin lesiones traumáticas ni infiltrativas evidentes.

Impresión:
Pequeño nódulo pulmonar izquierdo de naturaleza indeterminada sin variaciones de tamaño. Ateromatosis cálcica de arterias coronarias y arco aórtico.